Informe de TC de tórax

Hallazgos:
Tráquea y bronquios permeables. Secreciones en el árbol traqueal. No se observan nódulos pulmonares. Leve condensación subpleural basal posterior bilateral. Discreto derrame pleural bilateral. Grandes vasos de configuración y calibre conservado. Calcificaciones parietales en la aorta y las arterias coronarias. Corazón de tamaño normal. Linfonodos mediastínicos aumentados de tamaño en las regiones paratraqueales, ventana aortopulmonar, región subcarinal y cadena mamaria izquierda. El mayor de ellos se encuentra en la región subcarinal, mide 2,8 cm de diámetro. La densidad de estas adenopatías es homogénea, sin evidentes focos de necrosis. En la región periaórtica se observan también ganglios aumentados de tamaño, de hasta 1,4 cm de diámetro. Adenopatías hiliares bilaterales. En el arco anterior de la 3°, 4° y 5° costilla izquierda se observa proliferación ósea perióstica adyacente al cartílago costal sugerente de secuelas traumáticas a este nivel.

Impresión:
Adenopatías mediastínicas e hiliares bilaterales. Leve condensación subpleural basal posterior bilateral y discreto derrame pleural. Ateromatosis aórtica y de arterias coronarias.